TOMOGRAFÍA COMPUTADA DE TÓRAX
HALLAZGOS: Tráquea y bronquios principales permeables. En el parénquima pulmonar se advierte opacidades irregulares, posiblemente hipoventilatorias en la porción dependiente de ambos campos pulmonares. No observo áreas de condensación, nódulos ni signos de enfermedad pulmonar intersticial. Aorta y la arteria pulmonar mantienen calibre normal. Corazón de tamaño normal. No observo alteraciones pericárdicas. Aumento de calibre de la vena acigos y colaterales venosas por pared torácica anterior. No observo derrame pleural.